Informe de TC de tórax
Descripción de hallazgos: Tromboembolismo pulmonar, control lesión sospechosa. Se compara con examen del 2 de agosto de 2019. Hallazgos. Adecuado contraste de la arteria pulmonar y sus ramas. Artefacto de movimiento respiratorio, que disminuye la calidad de imagen. Persisten defectos de llene y dilatación de ramas subsegmentarias apical en lóbulo superior derecho y del segmento anterior del lóbulo superior izquierdo, ya no son visibles los defectos de ramas segmentarias ni de la rama lobar superior derecha. Tronco arterial pulmonar de calibre normal. Corazón aumentado tamaño a expensas de las cámaras izquierdas. No se observa derrame pericárdico. Aorta permeable de calibre normal, con placas de ateroma calcificadas parietales. Pequeñas adenopatías hiliares de hasta 8 mm a derecha. Algunos linfonodos mediastínicos menores de 10 mm. Sonda enteral avanzada a estómago. Derrame pleural laminar bilateral. Atelectasia parcial del lóbulo inferior izquierdo. Vía aérea principal permeable. Leve engrosamiento de las paredes bronquiales y algunas impactaciones mucosas de la vía aérea distal, especialmente en la base izquierda. Pequeño foco de condensación periférico de base pleural en el segmento superior del lóbulo inferior derecho, de densidad heterogénea y otras pequeñas imágenes de relleno alveolar peribroncovasculares en el lóbulo inferior derecho. Catéter central derecho con extremo distal en la unión cavo atrial. Sin lesiones óseas de carácter agresivo.
Impresión: Tromboembolismo pulmonar subsegmentario bilateral, sin signos de sobrecarga ventricular derecha. Resolución de trombos lobar y segmentarios descritos en examen previo. Dilatación de cavidades cardíacas izquierdas. Pequeños focos de relleno alveolar del lóbulo inferior derecho, uno de ellos podría corresponder a infarto - hemorragia pulmonar en evolución. Derrame pleural laminar bilateral. Pequeñas adenopatías hiliares bilaterales.